TC de tórax

Hallazgos:
Tráquea y bronquios permeables y de calibre normal. No se observan focos de condensación ni nódulos pulmonares. Banda lineal basal izquierda que puede ser de origen cicatricial o atelectásico subsegmentario. Banda de aspecto atelectásico en el lóbulo superior derecho. Formación quística de pared fina de 1,2 cm. de diámetro en el lóbulo inferior izquierdo. No se observan nódulos pulmonares ni focos de condensación. Superficies pleurales normales. Grandes vasos de configuración y calibre conservado. Ateromatosis aórtica y de arterias coronarias. Corazón de tamaño normal. Calcificaciones en los velos valvulares aórticos. No se observa linfonodos hiliares o mediastínicos aumentados de tamaño.

Impresión:
Examen sin evidencia de diseminación secundaria intra torácica.